Tomografía computada de tórax

Hallazgos:
No se identifican imágenes de condensación ni nódulos de carácter sospechoso. Moderado a severo enfisema centrolobulillar y paraseptal, Bandas atelectásicas subsegmentarias en la língula, lóbulo medio, y segmentos basales del LII. Superficies pleurales y pericardio sin alteraciones. Corazón de tamaño normal. Grandes vasos mediastínicos de trayecto y calibre normales. Placas de ateromas en aorta, origen de vasos supraórticos y coronarias. No se observan linfonodos mediastínicos aumentados de tamaño. Fractura del sexto arco costal izquierdo con signos de reparación en evolución. No se observan signos de una lesión destructiva a este nivel. No se observan colecciones o procesos expansivos de la pared torácica. Linfonodos axilares levemente aumentados de tamaño

Impresión:
Moderado a severo enfisema pulmonar Ateromatosis aorto-coronaria. Leve aumento de tamaño de linfonodos axilares, inespecífico. Fractura costal izquierda.